TC de tórax
Hallazgos: Tráquea y bronquios fuentes permeables. Secreciones en el tercio superior del lumen de la tráquea. Bronquiectasias cilíndricas en lóbulos inferiores con ocupación bronquial distal. Calcificación difusa de la vía aérea. Secuelas de traqueostomía. Persisten los focos de condensación y atelectasia con densidad de tejido adiposo en lóbulos inferiores, medio y língula, de similar tamaño y extensión. No se observa nuevos focos de condensación. Disminución de las áreas de vidrio esmerilado de los segmentos superiores de los lóbulos inferiores, del segmento posterior del lóbulo superior derecho y del segmento medial del lóbulo medio. Enfisema centroacinar leve, paraseptal basal bilateral y panacinar en el lóbulo inferior izquierdo. Nódulo de contorno lobulado en el segmento apicoposterior de lóbulo superior izquierdo de 10 mm, sin cambios. Otros nódulos en los lóbulos inferiores, estables. No se observa derrame pleural ni linfonodos mayores de 10 mm en el mediastino Corazón de tamaño normal. Derrame pericárdico leve. Aorta de calibre y trayecto normal. Ateromatosis calcificada de aorta y vasos supraaórticos. Gastrostomía, bien posicionada.
Impresión: Condensaciones y atelectasias compatibles con neumonía lipoidea, sin cambios significativos. Disminución del vidrio esmerilado bilateral. Enfisema pulmonar. Ateromatosis aórtica y de vasos supraaórticos. Algunas bronquiectasias bilaterales.